Informe de TC de tórax

Hallazgos:
Vía aérea principal permeable. Moderado derrame pleural izquierdo y leve a derecha, de similares características y cuantía que en estudio previo. Atelectasia parcial del lóbulo inferior izquierdo. Bandas atelectásicas basales derechas. Ha disminuido el engrosamiento septal liso en ambos lóbulos superiores. Disminución de las opacidades lineales y en vidrio esmerilado en el segmento anterior del lóbulo superior izquierdo. No han aparecido focos de condensación. No se observa neumotórax. Grandes vasos mediastínicos permeables y de calibre conservado. Corazón de tamaño normal, no se observa derrame pericárdico. Glándula tiroides aumentada de tamaño, con nódulos hipodensos bilaterales de hasta 9 mm a derecha. Catéter yugular derecho con actual talámica superior. No se observan adenopatías mediastínicas aumentadas de tamaño. Cambios degenerativos vertebrales multisegmentarios.

Impresión:
Moderado derrame pleural izquierdo y leve a derecha, de similar cuantía en estudio previo. Han disminuido los signos de edema pulmonar. Disminución de las opacidades del lóbulo izquierdo. El resto del estudio sin cambios significativos.